Informe de TC de tórax
Descripción de hallazgos: Se obtiene contraste adecuado de la arteria pulmonar y sus ramas. El tronco de la arteria pulmonar se observa de calibre normal. No se observa defectos de llene sugerentes de trombos hasta ramas segmentarias. Cámaras cardíacas aumentadas de tamaño. Calcificaciones parietales aórticas . Signos sugerentes de edema en el intersticio axial y periférico particularmente en las bases. Esto se asocia a opacidades en vidrio esmerilado difuso en ambos pulmones. Estos hallazgos pueden estar en relación con edema pulmonar por falla cardíaca. Sonda trans-esofágica avanzada hasta estómago. Derrame pleural laminar bilateral.